TC de tórax

Hallazgos:
Árbol traqueo-bronquial principal permeable. En este estudio se observa contenido hipodenso periférico de la arteria interlobar derecha, con un defecto de llene a nivel de una rama subsegmentaria del lobulo inferior derecho, en el cual se identifica unos focos de rellenos alveolar, con áreas en vidrio esmerilado, bien delimitado de predominio subpleurales, sugerntes de infartos. Nódulo pulmonar del segmento lateral del lobulo medio de 5 mm (imagen 90). Superficies pleurales y pericardio sin alteraciones. Corazón de tamaño normal. Adecuada relación VD/VI. Dispositivo de marcapasos en borde paraesternal superior izquierdo con electrodos en aurícula y ventrículo derecho. Grandes vasos mediastínicos de trayecto y calibre normales. La aorta ascendete mide 34 mm y el tronco de la arteria pulmonar mide 24 mm. Placas de ateroma calcificadas del arco aórtico. No se observan linfonodos mediastínicos aumentados de tamaño. Esqueleto torácico sin lesiones traumáticas ni infiltrativas evidentes.

Impresión:
Hallazgos sugerentes de infartos pulmonares seundarios a tromboembolismo pulmonar crónico. Pequeño nódulo pulmonar derecho, inespecífico. Ateromatosis coronaria